HALLAZGOS:
Examen técnicamente adecuado. Aorta torácica de calibre normal, con extensas placas de ateroma, muchas de ellas calcificadas, en su pared. En su segmento descendente se aprecia placa con úlcera de hasta 4 mm de profundidad. No hay evidencia de hematoma intramural. La arteria subclavia izquierda presenta un lúmen con una estenosis mayor al 50% del diámetro del vaso. En la arteria iliaca común izquierda se observa flap intimal y desplazamiento luminal de las calcificaciones, compatible con disección a ese nivel, la que se extiende hasta su bifurcación. Arterias iliacas internas con placas de ateromas calcificadas estenosantes. Arterias coronarias con calcificaciones. Resto de vasos torácicos de morfología conservada. No se observan defectos de llene en el árbol arterial pulmonar principal compatibles con trombos. Tronco de la arteria pulmonar de 19 mm de diámetro. Cámaras cardiacas de tamaño conservado, con relación VD/VI < 1. Linfonodos subcarinal e hiliar derecho calcificados. No se observa linfonodos mediastínicos mayores de 10 mm. Superficies pleurales y pericardio sin alteraciones. Árbol traqueo-bronquial principal permeable. Pulmones adecuadamente insuflados. Densidades reticulares gruesas con distribución predominantemente subpleural posterior y basal, asociadas a bronquiectasias por tracción. Enfisema centrolobulillar en lóbulos superiores. Nódulo sólido de 3 mm del lóbulo superior derecho. Esqueleto torácico sin lesiones. Quistes renales bilaterales. Dilatación de la vía biliar intra y extrahepática, que a nivel del colédoco intrapancreático mide 12 mm, sin factor obstructivo evidente.

IMPRESIÓN:
Signos sugerentes de úlcera penetrante en placa parietal del la aorta descendente intratorácica. Disección de la arteria iliaca común izquierda. Ateromatosis cálcica aórtica con estenosis mayor al 50% de la arteria subclavia izquierda y de ambas arterias iliacas internas. Los cambios descritos en el parénquima pulmonar son sugerentes de enfermedad pulmonar difusa, con patrón de posible UIP. Enfisema centrolobulillar. Quistes renales bilaterales. Dilatación de la vía biliar sin factor obstructivo evidente.